TC de tórax
Hallazgos: Vía aérea principal permeable. No se observa focos de condensación ni nódulos sospechosas. Leve derrame pleural izquierdo. Corazón de tamaño normal. Pericardio fino. Grandes vasos mediastínicos de calibre y trayecto normal. No se observa adenopatías mediastínicas, hiliares ni axilares. Masa cervical baja izquierda, homogénea, que desplaza hacia anterior la vena yugular interna y a posterior los vasos subclavios, disminuyendo su calibre sin infiltrarlos, mide 57 x 40 x 49 mm en los ejes anteroposterior, transverso y cefalocaudal. Se asocia a pequeñas adenopatías satélites de hasta 12 mm. En porciones visibles del abdomen destaca gran masa retroperitoneal visible parcialmente, mayoritariamente homogénea, que engloba y desplaza a anterior los vasos retroperitoneales y renales izquierdos, englobándolos sin infiltrarlos, que se extiende a craneal hacia el espacio retrocural izquierdo. Bazo aumentado de tamaño, mide 14 cm. Pequeña lesión hipodensa cortical del tercio medio del riñón derecha de 5 mm. Esqueleto torácico sin lesiones de aspecto agresivo.
Impresión diagnóstica: Masas retroperitoneal-retrocural y cervical izquierda, concordantes con neoplasia linfoproliferativa. Se sugiere complementar con TC de abdomen y pelvis para caracterización completa. Leve derrame pleural izquierdo. Esplenomegalia. Pequeña lesión renal derecha, de aspecto quístico.